Informe de TC de tórax
Antecedentes: Derrame pleural izquierdo.
Hallazgos: Tubo traqueal bien situado. Vías venosas en vena cava superior. Tráquea y bronquios permeables. Leve derrame pleural derecho y atelectasia en el lóbulo inferior en relación con el derrame. Derrame pleural izquierdo leve a moderado, con densidad en rango líquido, loculado en la región lateral, con atelectasia pasiva del parénquima adyacente. No se observan focos de condensación. Dilatación de aorta descendente. Contenido hemático periaórtico inferior de menor magnitud que en el estudio anterior. Vías venosas en vena cava superior. Corazón de tamaño normal. Linfonodos hiliares y mediastínicos sin alteraciones. Leve derrame pericárdico. Estructura ósea sin lesiones. Edema de pared torácica izquierda. Fractura de la sexta y séptima costilla izquierda, en la primera de ellas cabalgada.
Impresión diagnóstica: Derrame pleural izquierdo loculado, leve a moderado. Leve derrame pleural derecho. Leve derrame pericárdico.